Hallazgos: Árbol traqueobronquial permeable. Se observan algunas secreciones en el bronquio hacia el segmento anteromedial del lóbulo inferior izquierdo. Nódulos sólidos previamente descritos en el segmento lateral del lóbulo medio (imagen 150), en el segmento basal anterior del lóbulo inferior derecho (imagen 197) y en el segmento superior del lóbulo inferior izquierdo (imagen 103) y nódulos en vidrio esmerilado en segmento anterior del lóbulo superior derecho (Imagen 117), en el segmento superior del lóbulo inferior derecho (imagen 110), en el segmento basal lateral del lóbulo inferior derecho (imagen 201) y en segmento lateral del lóbulo inferior izquierdo (Imagen 171) sin variación de tamaño que respecto a estudio previo. No han aparecido nuevos nódulos sospechosos. No se observan focos de condensación. Enfisema centrolobulillar leve. Superficies pleurales con placas calcificadas de los vértices sin cambios respecto al estudio previo. Pericardio sin alteraciones. Grandes vasos mediastínicos de calibre conservado, con numerosas placas de ateromatosis en arco aórtico, aorta ascendente y descendente, y arterias coronarias. Corazón de tamaño normal. No se observan linfonodos mediastínicos aumentados de tamaño Lesión lítica expansiva en columna lumbar alta ya conocida, sin cambios respecto estudio previo. Espondilosis dorsal.
Impresión: Nódulos pulmonares sólidas y en vidrio esmerilado sin cambios respecto a estudio previo, inespecíficos. Enfisema centrolobulillar . Ateromatosis aórtica y coronaria. Lesión lítica de la columna lumbar alta sin cambios.